Informe de TC de tórax
Descripción de hallazgos: Numerosos nódulos pulmonares bilaterales de distribución al azar, la mayoría de contornos irregulares o lobulados, algunos cavitados, los de mayor tamaño alcanzan aproximadamente 2,6 cm de diámetro. El árbol traqueobronquial principal se observa permeable. No se observa linfonodos mediastínicos aumentados de tamaño. Cámaras cardiacas de tamaño normal. No se observa derrame pleural.
Impresión: Imágenes compatibles con metástasis pulmonares.